TC DE TÓRAX
HALLAZGOS: Se logra adecuado contraste a nivel de arteria pulmonar y ramas segmentarias. No se observa defectos de llene sugerentes de trombos. Corazón aumentado de tamaño, sin desviación de septo y con relación VD/VI menor a 1. No se observa derrame pericárdico. Ateromatosis coronaria. Aumento de calibre de la arteria pulmonar, mide 32 mm. Resto de los grandes vasos mediastínicos de trayecto y calibre normales. Ateromatosis aortica. Árbol traqueo-bronquial principal permeable, con tubo traqueal, bien posicionado. Pulmones hipoinsuflados. Persiste el compromiso pulmonar difuso caracterizado por bronquiectasias por tracción asociado a áreas de retículo de predominio basal y periférico y disminución del volumen pulmonar. Persiste el patrón de relleno alveolar multifocal y prácticamente difusos en ambos campos pulmonares. Se observa leve aumento de las opacidades en vidrio esmerilado en ambos lóbulos superiores, mayor a derecha. Mínimo derrame pleural izquierdo, de leve menor cuantía que en examen previo. Ya no se observa derrama a derecha. Adenopatía paratraqueal inferior derecha de 13 mm, sin cambios. Esqueleto torácico sin lesiones infiltrativas evidentes. Fracturas costales derechas no desplazadas. Cambios degenerativos a nivel de la columna dorsal. Sonda enteral, con extremo distal en yeyuno proximal. Vía venosa yugular izquierda, con extremo distal en vena cava superior. No se observan lesiones óseas destructivas. Fracturas costales derechas no desplazadas.
IMPRESIÓN: Examen negativo para tromboembolismo pulmonar. Enfermedad pulmonar difusa de con leve aumento de las opacidades en vidrio esmerilado a nivel de lóbulos superiores. Mínimo derrame pleural izquierdo, de leve menor cuantía que en estudio previo. No se observa derrame a derecha. Cardiomegalia. Ateromatosis aorto coronaria.